Tomografía computada de tórax
Hallazgos: Vía aérea principal permeable. Leve engrosamiento parietal bronquial difuso. No se observan focos de condensación. Nódulo pulmonar sólido de 5 mm en el segmento superior del lóbulo inferior derecho. No se observa derrame pleural. Dilatación de la aorta ascendente, mide aproximadamente 44 mm. No se observan calcificaciones parietales en la aorta ascendente tubular. Calcificaciones en los velos de la válvula aórtica. El tronco arterial pulmonar de calibre normal. Corazón de tamaño normal, calcificaciones coronarias, no se observa derrame pericárdico. La distancia mínima entre el pericardio y la cara interna del esternón es de 11 mm, medido a nivel de la articulación xifoidea. Sin lesiones óseas de carácter agresivo. Secuelas de fracturas costales a derecha.
Impresión: Ateromatosis aortocoronaria. Pequeño nódulo pulmonar del lóbulo inferior derecho de naturaleza indeterminada.